Hallazgos: Árbol traqueo-bronquial principal permeable, presentan calcificaciones en su pared. Se identifica una masa para cardiaca derecha de 65 mm x 49 mm , homogenea , densidad de partes blandas , con angulo obstuso , sin broncograma aereo, que impresiona de origen extrapulmonar. No se observan imágenes de condensación. Algunas imágenes de engrosamiento septal bibasal. En el lóbulo superior derecho se identifica un nódulo solidó , sin calcificaciones, que mide de 2.5 mm y otro de similares caracteristicas en el lóbulo medio de 3.5 mm. Superficies pleurales sin alteraciones. Corazón aumentado de tamaño en todas sus cavidades. Leve derrame pericardico. El tronco de la arteria pulmonar mide 35 mm y la raíz de la aorta mide aproximadamente 30 mm. Ateromatosis cálcica en relación a los vasos supraaórticos, callado aórtico y arterias coronarias. No se observan linfonodos mediastínicos aumentados de tamaño. Cambios degenerativos en columna de segmentos torácicos. . Marcapaso en región pectoral izquierda, con electrodos en aurícula y ventrículo derechos
Impresión diagnóstica: Masa paracardiaca derecha, posiblemente extrapulmonar , que puede ser mejor caracterizada por contraste Cardiomegalia Signos de hipertensión pulmonar Leve derrame pericárdico. Algunos signos de edema pulmonar intersticial. Nódulos pulmonares derechos indeterminados. Ateromatosis aortocoronaria.